Descripción de hallazgos: En el segmento lingular superior se observa una lesión nodular de 1,8 x 1 cm. de diámetro, de contornos espiculados, retráctil, que tracciona la cisura mayor adyacente y presenta broncograma aéreo en su interior. En el lóbulo superior derecho se observa un nódulo en vidrio esmerilado de 8 mm. y en el segmento lateral del lóbulo medio un nódulo de 4 mm. Leves imágenes de enfisema pulmonar. Superficies pleurales normales. Grandes vasos de configuración y calibre conservado. Corazón de tamaño normal. No se observan linfonodos hiliares o mediastínicos aumentados de tamaño. No se observan lesiones óseas.
Impresión: Nódulo pulmonar izquierdo de aspecto neoplásico. Pequeños nódulos en vidrio esmerilado derechos de naturaleza indeterminada que pueden corresponder a lesiones secundarias.